Tomografía computada de tórax

Descripción de hallazgos:
Árbol tráqueo-bronquial principal permeable. No se observan focos de condensación. Nódulo sólido subcisural de 10 mm en el segmento superior del lóbulo inferior izquierdo (imagen 230). Otros pequeños nódulos de 4 y 3 mm en los segmentos anteriores de los lóbulos superiores derecho e izquierdo respectivamente (imágenes 174 y 198), inespecíficos. Nódulo de 5 mm y morfología poligonal en el segmento superior del lóbulo inferior derecho, probablemente linfonodo intrapulmonar. Superficies pleurales y pericardio sin alteraciones. No se observa derrame pleural. Corazón de tamaño normal. Dilatación del tronco de la arteria pulmonar, mide 36 mm. El resto de los grandes vasos mediastínicos presentan trayecto y calibre normales. Adenopatía hiliar izquierda de 11 mm. Linfonodos epipericárdicos derechos de entre 4 y 5 mm. Esqueleto torácico sin lesiones de carácter agresivo. En segmentos del abdomen se identifica una lesión hipervascular en tercio medio del riñón derecho de 48mm, visible parcialmente en este estudio. Lesiones hepáticas hipodensas de aspecto quístico, el mayor en el segmento IV de 20 mm de diámetro. Nódulo suprarrenal izquierdo de 19 mm, con tejido adiposo macroscópico en su aspecto inferior.

Impresión:
Nódulo pulmonar izquierdo de naturaleza indeterminada. Se sugiere control en 3 a 6 meses. Dilatación de la arteria pulmonar. Adenopatía hiliar derecha. Masa hipervascular renal derecha de probable origen neoplásico, por lo que se sugiere evaluar dirigidamente. Quistes hepáticos. Mielolipoma suprarrenal izquierdo.